Informe de TC de tórax

Hallazgos:
Árbol tráqueo-bronquial principal permeable. Grandes vasos mediastínicos de trayecto y calibre normal. Pequeño granuloma calcificado en el lóbulo inferior derecho, sin cambios. Persiste opacidad triangular en el lóbulo inferior izquierdo, de aspecto residual, sin variación de acuerdo a examen previo. No se observa derrame pleural. No se observan linfonodos hiliares o mediastínicos aumentados de tamaño. Glándulas suprarrenales normales. Corazón de tamaño normal.

Impresión diagnóstica:
Control Ca vesical. Sin hallazgos sugerentes de diseminación secundaria intratorácica.